INFORME DE TC DE TÓRAX
HALLAZGOS: Hígado de forma, tamaño y densidad normales, Lesiones focales hepáticas de 36 y 38 mm en el segmento VI y de 28 mm en el segmento VIII que realzan en forma heterogénea tras la administración del medio de contraste. Múltiples masas intraabdominales a nivel gastrohepatico de 60 mm, en saco meno de 70 mm, ambas suprarrenales de 84 mm, de 50 mm pelviana izquierda, músculos psoas derecho e iliaco izquierdo. Vía biliar intra y extrahepática de calibre normal. Vesícula biliar distendida, de pared fina, con contenido homogéneo. Páncreas y bazo de forma y tamaño normales. Riñones normosituados, de forma, tamaño y grosor del parénquima normales. No se observa nefrolitiasis ni hidronefrosis. Vejiga moderadamente distendida, de pared fina, Útero de tamaño normal con DIU en su interior. No se observan masas anexiales. Aorta permeable, de calibre normal. vena cava inferior presenta imagen hipodensa en el lumen compatible con trombo que se extiende desde la región infrarrenal hasta la bifurcación , ambas venas iliacas comunes tambien presentan contenido endoluminal compatible con trombo. Estómago distendido, de pared fina. Intestino delgado y colon de disposición y calibre normales. Leve cantidad de iquido libre intrabdominal. Asociado a engrosamiento omental. Adenpopatías inguinales bilaterales. Aumento de atenuación del tejido celular subcutaneo. Nódulos subcutaneos a nivel hipogastrico. En el espesor del psoas derecho se observa una lesión hipodensa de 54 x 25 x 3 mm, de densidad líquida y realce periférico tras la administración de contraste.
IMPRESIÓN DIAGNÓSTICA: Múltiples masas abdominales, hepáticas, suprarrenales, retroperitoneales y subcutaneas compatibles con implantes secundarios Trombosis extensa de la vena cava inferior e iliacas. Edema del tejido celular subcutáneo.